Hallazgos:
Árbol tráqueo-bronquial principal permeable. Pulmones bien insuflados, sin imágenes de condensación. Han aparecido 3 nódulos en el lóbulo superior izquierdo, el mayor de 5 mm. El conglomerado de adenopatías paratraqueales altas izquierdas ha aumentado de tamaño, invadiendo el lóbulo tiroideo izquierdo y contactando el esófago, la tráquea y la arteria carótida izquierda. Corazón de tamaño normal. Ha aparecido moderado derrame pericardico, de 20 mm de espesor máximo. El engrosamiento parietal concéntrico del tercio medio del esófago se observa de menor magnitud (6mm) e igual extensión que el estudio anterior Grandes vasos mediastínicos de trayecto y calibre normal. Leve ateromatosis cálcica aórtica. No se observa derrame pleural.

Impresión diagnóstica:
Moderado derrame pericárdico. Masa paratraqueal izquierda alta, compatible con implante secundario, de mayor extensión que estudio anterior. Engrosamiento parietal esofágico de menor magnitud e igual extensión. Nódulos pulmonares de reciente aparición.